Informe de TC de tórax
Hallazgos: Árbol traqueo bronquial principal permeable, disminución del calibre del tercio medio del bronquio principal derecho. Tubo traqueal bien posicionado. En ambos campos pulmonares se advierte compromiso difuso caracterizdo por bronquiolectasias por tracción, áreas de condensación periféricas en lóbulos superiores y presencia de leve enfisema centro lobulillar, elementos ya presentes en estudio pre-operatorio. persiste también atelectasia cicatricial descrita. Atelectasia pasiva de los segmentos basales de ambos lóbulos inferiores en relación a derrame pleural bilateral de moderado a severo, alcanzando un espesor de 6 cm a derecha y 4.5 cm. a izquierda, no observo realce de las hojas pleurales. La aorta torácica de calibre normal, presenta extenso compromiso ateromatoso, hay una estenosis crítica del origen de la arteria subclavia izquierda. Arteria pulmonar de calibre normal. Corazón de tamaño normal. No observo alteraciones pericárdicas, calcificaciones en arterias coronarias. Sondas por esófago torácico con extremo distal dirigido al abdomen. No observo neumotórax. Aumento difuso de la densidad del tejido adiposo mediastínico y celular subcutáneo compatible con edema. Se observa linfonodos mediastínicos paratraqueal inferior aumentados de tamaño hasta 10 mm de diámetro menor.
Impresión: Moderado a severo derrame pleural bilateral asociado a atelectasia pasiva los lóbulos inferiores. Fibrosis pulmonar asociada a enfisema sin variaciones respecto a estudio pre-operatorio. No se observa nuevos focos de condensación parenquimatosa. Estenosis crítica de la arteria subclavia izquierda.